TOMOGRAFÍA COMPUTADA DE TÓRAX
DESCRIPCIÓN DE HALLAZGOS: Vía aérea principal permeable. Traqueostomía, bien posicionada. Engrosamiento parietal circunferencial y aumento de densidad del tejido adiposo circundante de la tráquea cervical inferior y torácica superior, de aspecto inflamatorio, con algunos linfonodos adyacentes levemente aumentados de tamaño hasta 10 mm No se observa focos de condensación. Atelectasias subsegmentarias bibasales y en las regiones posteriores de los lóbulos superiores. No se observa nódulos sospechosos. No se identifica derrame pleural ni neumotórax. Grandes vasos mediastínicos permeables y de calibre normal. Corazón de tamaño normal. No se observa derrame pericárdico. Algunos linfonodos mediastínicos menores de 10 mm. Lóbulo tiroideo izquierdo de menor tamaño e hipodenso. Nódulo hipodenso en el lóbulo tiroideo derecho de 13 mm. Atrofia de los músculos pectorales izquierdos. Secuelas traumáticas en arcos costales anteriores izquierdos, con fracturas consolidadas y calcificaciones en las partes blandas adyacentes.